TC de tórax

Descripción de hallazgos:
Árbol traqueo-bronquial principal permeable, con algunas secreciones mucosas. Traqueocele posterolateral derecho, sin signos de complicación. No se identifica focos de condensación. Bandas parenquimatosas retráctiles en los segmentos apical y posterior del lóbulo superior derecho asociadas a múltiples nódulos calcificados centrolobulillares de hasta 5 mm y algunas bronquiectasias. Opacidades nodulares en vidrio esmerilado en lóbulo superior y segmento superior del lóbulo inferior a izquierda, de hasta 17 mm. Bandas atelectásicas subsegmentarias en la língula y en el lóbulo inferior izquierdo. Superficies pleurales y pericardio sin alteraciones. Corazón de tamaño normal. Grandes vasos mediastínicos de calibre y trayecto normales. Adenopatía paraesofágica derecha inferior de 21 mm y adenopatía cervical inferior izquierda de 24 mm en el eje mayor. Otros linfonodos mediastínicos no mayores de 10 mm. Esqueleto torácico sin lesiones traumáticas ni infiltrativas evidentes. Engrosamiento parietal concéntrico del tercio inferior del esófago, que se extiende como una masa hacia el abdomen.

Impresión:
Engrosamiento parietal del esófago distal de aspecto neoplásico. Adenopatías mediastínicas y cervical inferior izquierda. Opacidades nodulares en vidrio esmerilado en pulmón izquierdo, de naturaleza indeterminada. Lesiones de aspecto secuelar en el lóbulo superior derecho.